Tomografía computada de tórax
Hallazgos: Examen técnicamente adecuado, con buena opacificación de la arteria pulmonar y sus ramas. No se observan defectos de llene en el árbol arterial pulmonar compatibles con trombos. Tronco de la arteria pulmonar de 24.5 mm de diámetro. Cámaras cardiacas de tamaño conservado, con relación VD/VI < 1. Metaplasia adiposa subendocardica lateral apical del ventrículo izquierdo, aneurisma adelgazado con metaplasia adiposa de pared inferior basal. Aneurisma de la arteria descendente anterior de 23 x 9 mm y otro sacular del tercio proximal de la arteria circunfleja de 19 x 10 mm, sin cambios respecto a estudio previo. Arteria coronaria derecha visible solo a nivel del origen, con oclusión total crónica conocida. Aorta torácica de calibre normal, sin alteraciones parietales. Adenopatías axilares y retropectorales bilaterales hasta 12 mm. Superficies pleurales y pericardio sin alteraciones. Árbol traqueo-bronquial principal permeable. Pulmones adecuadamente insuflados, sin imágenes de condensación ni nódulos. Banda atelectásica basal derecha. Esqueleto torácico sin lesiones traumáticas ni infiltrativas evidentes.
Impresión diagnóstica: Examen sin evidencias de tromboembolismo pulmonar, ni síndrome aórtico agudo. Cicatriz de infarto de la pared lateral y inferobasal del ventrículo izquierdo, esta última aneurismática. Aneurismas coronarios conocidos, sin cambios respecto a estudio previo.